TC de tórax

Hallazgos:
Estudio limitado por artefacto de movimiento. Vía aérea principal permeable. Pulmones hipoinsuflados, sin imágenes de condensación ni nódulos sospechosos. Derrame pleural bilateral, leve a izquierda y moderado a derecha, asociado a atelectasia lobar inferior derecha, a atelectasia segmentaria del lóbulo medio y atelectasias subsegmentarias del lóbulo inferior izquierdo. Corazón aumentado de tamaño, a expensas de cavidades izquierdas. No se observa derrame pericárdico. Grandes vasos mediastínicos de calibre normal. Placas de ateroma calcificadas en aorta y arterias coronarias. Adenopatías subcarinales y paratraqueales derechas, de hasta 13 mm, inespecíficas. Cambios degenerativos de la columna dorsal. No se observan lesiones traumáticas ni destructivas.

Impresión:
Derrame pleural bilateral, de moderada cuantía a derecha y leve a izquierda. Atelectasias lobar inferior derecha, segmentaria del lóbulo medio y subsegmentarias del lóbulo inferior izquierdo. Adenopatías mediastínicas, inespecíficas. Cardiomegalia.